Hallazgos: Tráquea y bronquios fuentes permeables, con secreciones en su lumen. Densidades centrolobulillares multifocales con morfología en “arbol en brote”, bilateral con predominio en los lóbulos superiores. En el segmento superior del lóbulo inferior derecho y segmento anterior del lóbulo superior izquierdo se observa sendas opacidades nodulares con centro hipodenso, de 13 y 10 mm de diámetro respectivamente. No se observa derrame pleural ni neumotórax. Grandes vasos mediastínicos de calibre y trayecto normales, con algunas placas de ateroma mixtas parietales aórticas y en troncos supraaórticos. Corazón de tamaño conservado. Linfonodos mediastínicos de tamaño normal. Nódulo heterogéneo en el lóbulo tiroídeo derecho de aproximadamente 25 mm. Extensa destrucción de la articulación gleno humeral derecha, caracterizada por múltiples erosiones en sacabocado, especialmente en la cabeza humeral, que también compromete el extremo distal de la clavícula y el acromion, asociado a un componente de partes blandas periarticular y un fragmento ostrocondral hacia la región posterior de 17 mm. rodeado por densidad de partes blandas. En los planos blandos de la región supra-escapular se identifica algunas colecciones líquidas con contenido denso, una de ellas impresiona en contacto con el plano cutáneo. Marcada osteopenia de cuerpos vertebrales.
Impresión: Imágenes compatibles con TBC con diseminación endobronquial. Extenso compromiso erosivo con componente de partes blandas gleno-humeral derecho asociado a colecciones líquidas de los planos blandos dorsales posiblemente de la misma etiología. Nódulo tiroideo derecho. Ateromatosis cálcica aórtica y de tronco supraaórticos.